INFORME DE TC DE TÓRAX

HALLAZGOS:
Examen técnicamente adecuado, con buena opacificación de la arteria pulmonar y sus ramas. No se observan defectos de llene en el árbol arterial pulmonar compatibles con trombos. Tronco de la arteria pulmonar de 24 mm de diámetro. Cámaras cardiacas de tamaño conservado, con relación VD/VI < 1. Pericardio sin alteraciones. Grandes vasos mediastínicos sin alteraciones. No se observan linfonodos mediastínicos aumentados de tamaño. Engrosamiento pleural difuso a izquierda con disminución de la expansión del pulmón izquirdo Árbol traqueo-bronquial principal permeable. Pulmones sin imágenes de condensación ni nódulos. Bandas atelectásicas subsegmentarias izquierdas, principalmente en el lóbulo inferior y en el segmento lingular. Esqueleto torácico sin lesiones.

IMPRESIÓN:
Examen sin evidencias de tromboembolismo pulmonar. Engrosamiento pleural difuso a izquierda.